Tomografía computada de tórax
Descripción de hallazgos: Aorta torácica de calibre y trayecto conservado en todos sus segmentos, con presencia de placas de ateromatosis calcificada, que predominan en el arco aórtico. No se identifica aumento de densidad espontánea en su pared compatible con hematoma intramural, salientes de perfil sugerentes de úlceras penetrantes ni signos de disección aórtica. Tronco de la arteria pulmonar de 22 mm de diámetro aproximado. El resto de los grandes vasos mediastínicos y troncos supraaórticos también presentan calibre habitual. Ateromatosis calcificada en troncos supra aórticos, arterias coronarias y plano valvular aórtico Corazón de tamaño normal. No se identifican adenopatías mediastínicas. No se observa derrame pleural ni pericárdico. Árbol traqueo-bronquial principal permeable. No se identifican nódulos pulmonares sospechosos ni focos de condensación. Algunas bandas atelectásicas subsegmentarias en ambos segmentos basales superiores y en las bases de los campos pulmonares. No se identifican lesiones óseas torácicas destructivas.
Impresión diagnóstica: Examen sin hallazgos sugerentes de síndrome aórtico agudo. Ateromatosis calcificada aórtica, troncos supraaórticos, arterias coronarias y plano valvular aórtico.